INFORME DE TC DE TÓRAX

HALLAZGOS:
Adecuada opacificación de arteria pulmonar y sus ramas. Arteria pulmonar de calibre normal con un diámetro de 2.9 cm. Aorta elongada de calibre normal en las porciones ascendente, arco aórtico y descendente. Placas de ateroma que no disminuyen el calibre vascular, algunas de ellas calcificadas. No se observan defectos de llene a nivel de arteria pulmonar ni sus ramas. La relación VD/VI es menor a 1. Arbol traqueo bronquial principal permeable. Linfonodo mediastínico subcarinal calcificado, así como también en la división del bronquio intermediario. Parénquima pulmonar sin alteraciones.

IMPRESIÓN:
Leve ateromatosis cálcica aórtica y elongación.